TC DE TÓRAX

HALLAZGOS:
Examen técnicamente adecuado, con buena opacificación de la arteria pulmonar y sus ramas. No se observan defectos de llene en el árbol arterial pulmonar compatibles con trombos. Tronco de la arteria pulmonar de 27 mm de diámetro. Cámaras cardiacas de tamaño conservado, con relación VD/VI < 1. Grandes vasos mediastínicos sin alteraciones. Tortuosidad de los vasos supraaórticos. Ateromatosis cálcica aórtica y en vasos supraaórticos. No se observan linfonodos mediastínicos aumentados de tamaño. Pericardio sin alteraciones. Árbol traqueo-bronquial principal permeable. Derrame pleural leve bilateral de mayor cuantía a izquierda. Neumomediastino y enfisema subcutáneo toraco cervical derecho y hacia paredes posterolaterales del abdomen superior de mayor magnitud a izquierda. Atelectasia de los segmentos basales del lóbulo inferior izquierdo. Atelectasias subsegmentarias basales derechas. No se identifican imágenes de condensación ni nódulos mayores de 6mm. Esqueleto torácico sin lesiones. Clips quirúrgicos en epigastrio.

IMPRESIÓN:
Examen sin evidencias de tromboembolismo pulmonar. Atelectasia de segmentos basales del lóbulo inferior izquierdo y subsegmentaria basal derecha. Derrame pleural leve bilateral de mayor magnitud a izquierda. Neumomediastino y enfisema subcutáneo posiblemente en contexto postquirúrgico reciente.